Tomografía computada de tórax
Hallazgos: Árbol tráqueo-bronquial principal permeable. Grandes vasos mediastínicos de trayecto y calibre normal. Pulmones bien insuflados, sin imágenes de condensación ni nódulos sospechosos, nodulo de 3 mm. de alta densidad, aspecto calcificado, en el LID. No se observa derrame pleural. No se observa linfonodos mediastínicos aumentados de tamaño. Corazón de tamaño normal. Masa renal izquierda con severa hidronefrosis asociada.
Impresión diagnóstica: Masa renal izquierda de aspecto neoplásico.